Tomografía computada de tórax

Hallazgos:
Aorta y arteria pulmonar de calibre normales. Corazón de tamaño conservado. No hay derrame pleural ni pericárdico. Pequeños ganglios de menos de 10 mm en la región paratraqueal alta y prevascular, no confluentes. Tráquea y vía aérea central permeable, compromiso pulmonar difuso, caracterizado por opacidad en vidrio esmerilado, y escasa opacidad reticular, de distribución difusa comprometiendo ambos campos pulmonares. No hay áreas de consolidación.

Impresión diagnóstica:
Alteración pulmonar difusa en vidrio esmerilado, plantea como primera posibilidad una infección por germen oportunista (Neumocystis). Pequeñas adenopatías mediastínicas altas.